INFORME DE TC DE TÓRAX

DESCRIPCIÓN DE HALLAZGOS:
Árbol tráqueo-bronquial principal permeable. No se observan imágenes de condensación. Nódulo sólido de 5 mm en segmento basal lateral del LII. Nódulo sólido de 3 mm en el segmento apicoposterior del LSI. Nodulo solido de 5 mm en el segmento apical del LSD. Banda atelectásica basal derecha. Leve derrame pleural derecho. Grandes vasos mediastínicos de trayecto y calibre normal. No se observa linfonodos mediastínicos aumentados de tamaño. Corazón de tamaño normal.

IMPRESIÓN DIAGNÓSTICA:
Pequeños nodulos pulmonarse de naturaleza indeterminada Leve derrame pleural derecho.